Informe de TC de tórax

Descripción de hallazgos:
Árbol tráqueo-bronquial principal permeable. Múltiples focos de relleno alveolar y en vidrio esmerilado, bilaterales, de predominio en lóbulos superiores y en el lóbulo medio. Opacidades en banda de aspecto atelectásico bibasales. Grandes vasos mediastínicos de trayecto y calibre normal. No se observa derrame pleural. No se identifica neumotórax ni neumomediastino. No se observa linfonodos mediastínicos aumentados de tamaño. Corazón de tamaño normal. Incidentalmente se aprecia un nódulo tiroideo izquierdo.

Impresión diagnóstica:
Múltiples pequeños focos de relleno alveolar y en vidrio esmerilado bilaterales, que dado el contexto clínico pueden tener un origen infeccioso. Se sugiere controlar. Nódulo tiroideo izquierdo, se sugiere ecografía diferida.